Informe de TC de tórax

Descripción de hallazgos:
Tráquea y bronquios de calibre normal, permeables. No se identifican lesiones nodulares sólidas pulmonares ni áreas de condensación. Nódulos mixtos de 5 mm en lóbulo inferior derecho con área sólida de 2 mm (imagen 216, 225)). Superficies pleurales lisas. Corazón de tamaño normal. Arteria pulmonar de calibre conservado. Aorta de calibre y trayecto normales. Vena cava superior y troncos vasculares supraaórticos de calibres normales. No se identifican adenopatías mediastínicas ni axilares. Pared del tórax continua. No se identifican lesiones óseas destructivas. Cambios degenerativos de la columna dorsal y manubrio esternales.

Impresión diagnóstica:
Nódulos pulmonares indeterminados en lóbulo inferior derecho, pudieran ser de naturaleza inflamatoria, se sugiere controlar.